Hallazgos:
Árbol tráqueo bronquial principal permeable. Persiste sin cambios los nódulos en el lóbulo inferior izquierdo de 3 mm (imagen 109 y 154) y el nódulo de 3 mm en el segmento basal posterior del lóbulo inferior derecho (imagen 163). Imagen aislada de enfisema en el segmento apical del lóbulo superior derecho y paraseptal en el segmento ápico posterior del lóbulo superior izquierdo sin cambios. Superficies pleurales y pericardio sin alteraciones. Corazón de tamaño normal. Grandes vasos mediastínicos de calibre y trayecto normales, permeables. Linfonodos mediastínicos de tamaño normal. Nódulo de 7 mm en el lóbulo tiroídeo izquierdo. Esqueleto torácico sin lesiones traumáticas ni destructivas.

Impresión:
Pequeños nódulos pulmonares bilaterales sin cambios respecto a estudio del 24/06/2014, lo que otorga caracteres de benignidad. Leve enfisema pulmonar sin cambios. Nódulo tiroídeo izquierdo.